Hallazgos:
Árbol traqueobronquial principal permeable. Engrosamiento de las paredes bronquiales. Engrosamiento nodular parietal en el bronquio fuente derecho, no presente en estudio previo, que probablemente corresponde a secreción. Algunas opacidades mal definidas en vidrio esmerilado centrolobulillares de predominio en lóbulos superiores. Nódulos sólidos adosados a vasos y pleura de aspecto benigno en el segmento basal posterior del LII (imagen 129), en el segmento anterior del LSD (imagen 68) y en el segmento basal lateral del LII (imagen 111), sin cambios. Superficies pleurales y pericardio sin alteraciones. Grandes vasos mediastínicos de calibre y trayecto normales. No se observan linfonodos mediastíncos aumentados de tamaño. Esqueleto toráxico sin lesiones traumáticas ni infiltrativas.

Impresión diagnóstica:
Signos de bronquiolitis respiratoria relacionada al tabaco. Pequeños nódulos pulmonares de naturaleza indeterminada.